Informe de TC de tórax
Hallazgos: Árbol traqueo-bronquial principal permeable. No se observa imágenes de condensación ni nódulos. Superficies pleurales y pericardio sin alteraciones. Corazón de tamaño normal. Grandes vasos mediastínicos de trayecto y calibre normales. No se observan linfonodos mediastínicos aumentados de tamaño. Linfonodo paratraqueal inferior derecho prominente, sin cambios. Esqueleto torácico sin lesiones traumáticas ni infiltrativas evidentes. Nódulo tiroídeo izquierdo de 14 x 16 x 23, que en estudio previo medía 19 x 23 x 30 mm en sus diámetros mayores.
Impresión diagnóstica: Examen sin evidencia de diseminación intratorácica de primario conocido. Nódulo tiroídeo izquierdo, de menor tamaño.